Tomografía computada de tórax

Descripción de hallazgos:
Árbol traqueo bronquial principal permeable. Pulmones adecuadamente insuflados. Persiste el nódulo de 5 mm en el segmento apical del LSD (imagen 50). No se observa nódulos pulmonares sospechosos. Opacidades micronodulares en vidrio esmerilado, de distribución en centrolobulillar en lóbulo superior izquierdo, asociadas a pequeñas bronquiolectasias, presentes en examen previo y sin cambios significativos. Superficies pleurales y pericardio sin alteraciones. Corazón de tamaño normal. Grandes vasos mediastínicos de calibre y trayecto normales. Esqueleto torácico sin lesiones destructivas.

Impresión:
Pequeño nódulo pulmonar de lóbulo superior derecho estable en tamaño. Resto del examen sin cambios significativos.